Descripción de hallazgos: Árbol tráqueo-bronquial principal permeable. Tubo traqueal cercano a la carina. Grandes vasos mediastínicos de trayecto y calibre normal. Vía venosa en vena cava superior. Derrame pleural bilateral leve a moderado, simétrico. Condensación de lóbulos inferiores mayor a derecha. El derrame ha disminuido levemente al comparar con examen del 10 de marzo. Opacidad en vidrio esmerilado en el segmento apical del lóbulo superior derecho inespecífico. No se observa linfonodos mediastínicos aumentados de tamaño. Corazón de tamaño normal. Derrame pericárdico leve. Sonda enteral avanzada al abdomen.
Impresión: Derrame pleural bilateral. Condensación atelectásica en lóbulos inferiores. Derrame pericárdico leve.